Tomografía computada de tórax

Hallazgos:
Examen técnicamente adecuado, con buena opacificación de la arteria pulmonar y sus ramas. No se observan defectos de llene en el árbol arterial pulmonar compatibles con trombos. Tronco de la arteria pulmonar de 26 mm de diámetro. Cámaras cardiacas de tamaño conservado, con relación VD/VI menor a 1. Resto de los grandes vasos mediastínicos de calibre conservado. Placas de ateroma en arco aórtico y vasos supra aórticos. Adenopatías subcarinal y precarinal de hasta 12 mm. No observo derrame pleural Árbol traqueo-bronquial principal permeable. Extensa panalización predominantemente hacia la periferia y en ambas bases pulmonares, mayor a derecha, asociado a bronquiectasias por tracción. Masa sólida de aspecto neoplásica en el lóbulo superior derecho, en íntimo contacto con la superficie pleural, que mide aproximadamente 54 x 40 mm, con extensión hacia el hilio ipsilateral, parcialmente definida, con amputacion bronquial segmentaria y subsegmentaria y que determina compresión y disminución del calibre de la arteria para el lóbulo superior derecho, con adecuada representación de los segmentos distales. Foco de condensación en el segmento posterior de lóbulo superior derecho. En el esqueleto torácico no se observan lesiones óseas destructivas.

Impresión:
Examen sin evidencias de tromboembolismo pulmonar. Masa de aspecto neoplásica en lóbulo superior derecho, según lo descrito. Adenopatías mediastínicas. Enfermedad pulmonar intersticial difusa, fibrosante, compatible con UIP. Foco de condensación en segmento posterior de lóbulo superior derecho. Ateromatosis aórtica y de vasos supraaórticos.